Informe de TC de tórax
Descripción de hallazgos: Árbol traqueo bronquial principal permeable. Bandas atelectásicas en los lóbulos inferiores. No se observa focos de condensación. No se observa derrame pleural. Derrame pericardio laminar. Cámaras cardíacas de tamaño normal. Las estructuras vasculares mediastínicas no presentan alteraciones. No se observan linfonodos mediastínicos aumentados de tamaño. Adenopatías axilares bilaterales.